DESCRIPCIÓN DE HALLAZGOS:
Árbol traqueo-bronquial principal permeable. Atelectasia parcial del lóbulo inferior izquierdo y del segmento basal posterior del lóbulo inferior derecho. Bandas atelectásicas en el lóbulo superior derecho. Moderado derrame pleural izquierdo de densidad de agua, sin signos de loculación ni realce de las hojas pleurales. No se observan focos de condensación ni nódulos pulmonares sospechosos. Corazón de tamaño normal. Pericardio sin alteraciones. Grandes vasos mediastínicos de calibre conservado. Catéter venoso central derecho, de inserción periférica, con extremo distal en aurícula derecha. Adenopatía paratraqueal superior derecha de 13 mm. No observo otras adenopatías mediastínicas, hiliares ni axilares. Esqueleto torácico sin lesiones óseas de aspecto agresivo.

IMPRESIÓN:
Moderado derrame pleural izquierdo. Atelectasias bilaterales. Adenopatía mediastínica derecha.